Informe de TC de tórax

Hallazgos:
Árbol traqueo-bronquial principal permeable. Masa pulmonar heterogénea e irregular de 33 mm en el segmento superior del lóbulo inferior derecho, con múltiples nódulos pleurales derechos de hasta 20 mm y engrosamiento pleural masinforme adyacente a pleura mediastínica. En la región superior derecha también se observa un nódulo pleural. Opacidades en de relleno alveolar y en vidrio esmerilado del parénquima circundante a la lesión principal. Estos hallazgos se asocian a la presencia de adenopatías hiliares y paracardíaca derechas. En el lóbulo inferior izquierdo se observa engrosamiento bronquial difuso asociado a algunos nódulos centrolobulillares en vidrio esmerilado, así como también algunas atelectasias basales. Leve derrame pleural derecho asociado a atelectasia pasivas. No se observa derrame pleural a izquierda. Corazón de tamaño normal. Grandes vasos mediastínicos de trayecto y calibre conservados. Ateromatosis calcificada aórtica. Arteria subclavia derecha aberrante como variante. Catéter venoso yugular derecho con extremo distal en vena cava superior. Esqueleto torácico sin evidencia lesiones óseas traumáticas ni destructivas.

Impresión:
Masa neoplásica en lóbulo inferior derecho, asociada a metástasis pleurales Adenopatía hiliares y epipericárdica derecha. Opacidad de relleno alveolar y en vidrio esmerilado circundante a la masa, engrosamiento bronquial y nódulos centrolobulillares basales izquierdos, como signos de compromiso infeccioso. Leve derrame pleural derecho.